Tomografía computada de tórax

Hallazgos:
Árbol tráqueo bronquial principal permeable, algunas secreciones en la tráquea. No se observan imágenes de condensación ni nódulos mayores a 3 mm. Enfisema centrolobulillar y paraseptal leve en lóbulos superiores. Superficies pleurales y pericardio sin alteraciones. Corazón de tamaño normal. Grandes vasos mediastínicos de calibre y trayecto normales. Ateromatosis cálcica de la aorta. Reservorio de quimioterapia en región infraclavicular izquierda con extremo distal de catéter en vena cava superior. No se observan linfonodos mediastínicos aumentados de tamaño. Esqueleto torácico sin lesiones traumáticas ni destructivas.

Impresión:
Examen sin evidencias de diseminación intra torácica. Leve enfisema pulmonar. Ateromatosis aórtica.